Tomografía computada de tórax
Descripción de hallazgos: Árbol traqueo bronquial principal permeable. Foco de condensación y atelectasia en los segmentos basal posterior y lateral del LII asociado a derrame pleural moderado, sin signos de tabicación. Opacidades en vidrio esmerilado parchadas, posiblemente por hipoinsuflación. Derrame pleural laminar derecho. Atelectasia parcial y subsegmentaria del LID, LM y língula. Pericardio sin alteraciones. Grandes vasos mediastínicos de calibre y trayecto normales.Ateromatosis cálcica aórtica. Corazón de tamaño normal. Calcificaciones coronarias. Linfonodos mediastínicos paratraqueales inferiores izquierdos, derechos e hiliares bilaterales aumentados de tamaño hasta 13 mm. Tiroides aumentada de tamaño a expensas de lóbulo izquierdo, con nódulos bilaterales de hasta 5 mm. Catéter venoso central con extremo distal en tronco braquiocefálico derecho. No se observan lesiones óseas traumáticas ni destructivas en esqueleto torácico.
Impresión: Foco de condensación y atelectasia en lóbulo inferior izquierdo asociado a derrame pleural moderado. Derrame pleural laminar basal derecho. Adenopatías mediastínicas e hiliares bilaterales.